Informe de TC de tórax
Hallazgos: Vía aérea central principal permeable. Extensas áreas de opacidad en vidrio esmerilado de distribución predominantemente periférica en todos los lóbulos pulmonares, asociadas a engrosamiento liso septal. Hacia el aspecto basal y posterior de los lóbulos inferiores también se agregan focos de condensación y relleno alveolar. Otro pequeño foco de condensación en segmento superior del lóbulo inferior derecho. Corazón tamaño normal. Superficies pleurales y pericardio sin alteraciones. Tronco de la arteria pulmonar de calibre normal, mide 28mm. Aorta torácica de calibre normal. Finas calcificaciones parietales en origen de troncos supraaórticos. Linfonodos mediastínicos menores de 10mm. Esqueleto torácico sin lesiones agresivas. Cambios degenerativos en columna.
Impresión: Hallazgos altamente sospechosos de neumonía Covid 19. Leve ateromatosis de vasos supraaórticos.